TC de tórax

Descripción de hallazgos:
Árbol traqueo-bronquial principal permeable. Focos de atenuación en vidrio esmerilado periféricos en los lóbulos inferiores, en los segmentos basales anteriores. No se observa nódulos sospechosos ni focos de condensación. Superficies pleurales y pericardio sin alteraciones. Corazón de tamaño normal. Grandes vasos mediastínicos de trayecto y calibre normales. No se observa linfonodos mediastínicos aumentados de tamaño. Esqueleto torácico sin lesiones traumáticas ni destructivas.

Impresión:
Focos de vidrio esmerilado en lóbulos inferiores, inespecíficos, pudieran ser de origen inflamatorio. Se sugiere controlar.